Antecedentes:
Disfagia lógica.

Hallazgos:
Vía aérea principal permeable. Secreciones en la tráquea. Pequeño nódulo traqueal derecho de 5 mm inespecífico. No se observan imágenes de condensación. Opacidad nodular alargada de contorno irregular de 5 mm en el segmento superior del lóbulo inferior del pulmón izquierdo (imagen 171). Nódulos sólidos 5 mm en segmento basal anterior y de 5 mm calcificado en el segmento basal medial del lóbulo inferior derecho (imagen 249 y 278). Nódulo sub-sólido de 6 mm en segmento basal lateral del lóbulo inferior izquierdo (imagen 236). No se observan otros nódulos pulmonares mayores de 5 mm de diámetro. Trazas de enfisema centrolobulillar bilateral. Corazón de tamaño normal. Pericardio fino. No se observa derrame pleural. Hernia diafragmática izquierda con un saco de contenido de tejido adiposo hacia torax, hernia de bochdalek. Grandes vasos mediastínicos de trayecto y calibre conservado. Tronco de la arteria pulmonar de 30 mm de diámetro. Ateromatosis aórtico-coronario de vasos supra-aórticos. El linfonodo sub-carinal de 10 mm de diámetro. Esófago levemente dilatado, con pared de grosor normal y cambio de calibre de la unión gastroesofágica. Nódulo tiroideo derecho de 8 mm de diámetro. Fractura antigua por aplastamiento de cuerpo vertebral de L1 y espondilosis dorsal multisegmentaria por no se observan otras lesiones óseas traumáticas ni destructivas.

Impresión:
Leve dilatación del esófago torácico. Opacidad nodular pulmonar de morfología irregular en el lóbulo inferior izquierdo. Se sugiere controlar. Pequeña imagen nodular traqueal